HALLAZGOS: Árbol traqueo-bronquial principal permeable. Atelectasias lineales en lóbulo medio y lingular. Persiste pequeño nódulo sólido de 3 mm en el LSD (imagen 99), sin cambios respecto a estudio previo. No se identifican focos de condensación ni otros nódulos. Superficies pleurales y pericardio sin alteraciones. Corazón de tamaño normal. Grandes vasos mediastínicos de trayecto y calibre normales. Como variante anatómica, se identifica arco aórtico bovino. No se observan linfonodos mediastínicos aumentados de tamaño. Esqueleto torácico sin lesiones. Reservorio en pared torácica anterior derecha, con extremo de catéter en vena cava superior.
IMPRESIÓN: Pequeño nódulo en el LSD, sin cambios.